TC de tórax
Hallazgos: Se logra adecuado contraste de arteria pulmonar a nivel del tronco y ramas segmentarias. No se observan defectos de llene sugerentes de trombos. Arteria pulmonar de calibre aumentado, mide 32 mm a nivel de la bifurcación. Corazón aumentado de tamaño a expensas de cavidades derechas. Hipertrofia ventricular derecha y desviación del septo a izquierda. Relación VD/VI mayor a 1. Leve derrame pericárdico. Aumento de calibre de las arterias bronquiales. Arterias pulmonares periféricas aumentadas de calibre. Arbol tráqueo-bronquial principal permeable. Aorta de trayecto y calibre normal. Pulmones bien insuflados, sin imágenes de condensación ni nódulos. Múltiples opacidades con atenuación en vidrio esmerilado, algunas centrolobulillares. No se observa derrame pleural. No se observa linfonodos mediastínicos aumentados de tamaño.
Impresión diagnóstica: Examen negativo para TEP. Opacidades difusas en vidrio esmerilado cuyo diagnóstico diferencial es amplio, entre los cuales cabe destacar hemorragia alveolar. Aumento del calibre de arteria pulmonar concordante con antecedente de hipertensión pulmonar. Aumento de calibre de arterias bronquiales.